Hallazgos: Tráquea y bronquios permeables. No se observan focos de condensación. Opacidades lineales y escasos cambios fibrosos la regiones inferiores, sin cambios al comparar con estudio previo. No se observa derrame pleural. Arteria pulmonar aumentada de calibre, mide 31 mm. Aorta ascendente dilatada con un diámetro máximo en la región tubular de 48 mm. Endoprótesis aórtica desde el cayado al tercio medio de la aorta descendente sin signos de migración. En el cayado se observa una dilatación aneurismática con un diámetro de 6,2 cm y medía 6 cm en el estudio previo, en el eje axial. La aorta descendente distal de calibre conservado, mide 31 mm. Aterosclerosis de aorta abdominal. Corazón aumentado de tamaño, impresiona sin cambios. No se observan adenopatías hiliares o mediastínicas. Estructura ósea sin lesiones destructivas. Cambios degenerativos de columna
Impresión: Aneurisma de aorta ascendente sin cambios significativos. Endoprótesis en el cayado y aorta descendente sin signos de migración. Dilatación aneurismática en el cayado de leve mayor diámetro que en estudio previo. Aterosclerosis aórtica y coronaria.